Tomografía computada de tórax

Hallazgos:
Tráquea y bronquios principales permeables. No se observan imágenes de condensación. Pequeños nódulos de 4 y 2 mm en lóbulo superior derecho (imagen 104) y en segmento superior del lóbulo inferior izquierdo (imagen 156). Nódulo calcificado en língula, benigno (imagen 156). Bandas atelectásicas en segmento anterior del lóbulo superior derecho y lóbulo medio. Pericardio sin alteraciones. No se observa derrame pleural. Grandes vasos mediastínicos de calibre y trayecto conservados. Escasas placas ateromatosas en aorta. No se observan adenopatías mediastínicas ni axilares. Linfonodos calcificados mediastínicos e hiliares derechos. Pequeñas lesiones líticas en cuerpos vertebrales, las de mayor tamaño en esqueleto torácico de hasta 7 mm en T2 y T5.

Impresión:
Nódulos pulmonares sólidos de naturaleza indeterminada. Lesiones líticas en cuerpos vertebrales de aspecto indeterminado. Mínima ateromatosis aórtica.